TOMOGRAFÍA COMPUTADA DE TÓRAX

HALLAZGOS:
Examen técnicamente adecuado, con buena opacificación de la arteria pulmonar y sus ramas. No se observa defectos de llene en el árbol arterial pulmonar compatibles con trombos. Tronco de la arteria pulmonar de 27 mm de diámetro. Cámaras cardiacas de tamaño conservado, con relación VD/VI < 1. Válvula aórtica protésica. Pericardio sin derrame. Dilatación de la aorta ascendente, alcanza 43 mm de diámetro. Moderado compromiso ateromatoso aórtico hipodenso difuso y circunferencial e irregular, con calcificaciones marginales, con extensión a troncos supraaórticos. No se observa flap de disección ni hematomas intramurales. No se observa linfonodos mediastínicos ni hiliares aumentados de tamaño. Árbol traqueo-bronquial principal permeable. Pulmones adecuadamente insuflados, sin imágenes de condensación. En el segmento apical del lóbulo superior derecho se identifica una opacidad nodular, mal delimitada, estrellada, de 12 mm en su eje mayor, que determina retracción del parénquima adyacente, con bronquiolectasias por tracción y leve retracción pleural (Imagen 39). Otra imagen similar, más pequeña, de 8 mm más apical (Imagen 28) en el mismo lóbulo. Se observa dos nódulos sólidos, en el segmento apical del lóbulo superior derecho, ambos de 4 mm (Imagen 35 e imagen 43) y en el segmento posterior del lóbulo superior derecho, se observa uno de 5 mm (Imagen 61). No se observa derrame pleural. En el tejido adiposo extrapleural, adyacente al margen antero-lateral derecho de los cuerpos vertebrales T6-T7, en relación a las uniones costo vertebrales, se identifica una masa de partes blandas, de densidad heterogénea, con componente adiposo, con tenue realce tras la administración de medio de contraste, que contacta los cuerpos vertebrales, que mide aproximadamente 23 x 49 x 44 mm en sus ejes transverso, anteroposterior y longitudinal respectivamente. No hay un evidente extensión a los neuroforámenes. Esqueleto torácico sin lesiones traumáticas ni infiltrativas evidentes. Alambres de esternotomía continuos.

IMPRESIÓN:
Examen sin evidencias de tromboembolismo pulmonar. Masa sólida paravertebral derecha, posiblemente tumor neurogénico con degeneración adiposa, considerar Schwannoma. Se suugiere complementar estudio con RM de columna dorsal con contraste. Opacidades pulmonares focales en segmento apical del lóbulo superior derecho, de naturaleza indeterminada. Se sugiere controlar en 3 meses. Pequeños nódulos pulmonares de naturaleza indeterminada. Dilatación de la aorta ascendente. Ateromatosis aórtica.